TC de tórax
Antecedentes clínicos: Dolor abdominal.
Hallazgos: Tráquea y bronquios permeables. No se observan focos de condensación. Nódulos periféricos calcificados en el segmento basal posterior izquierdo sin otras hallazgos. No se observan nódulos mayores de 4 mm. Superficies pleurales normales. Aorta torácica y arteria pulmonar de calibre conservado. Corazón de tamaño normal. Linfonodos hiliares o mediastínicos sin alteraciones. Pequeño nódulo tiroideo izquierdo menor de 10 mm. Estructura ósea sin lesiones.
Impresión diagnóstica: Pequeñas calcificaciones parenquimatosas izquierdas residuales.